Hallazgos: Árbol traqueo-bronquial principal permeable. No se observan focos de condensación. Bandas atelectásicas basales. En el segmento basal anterior del lóbulo inferior derecho y adyacente al diafragma se identifica la opacidad nodular de 10 mm de diámetro mayor ya conocida, la cual no presenta cambios respecto al estudio previo. Pequeña opacidad nodular de morfología poligonal en lóbulo inferior izquierdo de 4 mm, con el aspecto de un linfonodo intrapulmonar, no muestra cambios. No han aparecido nuevos nódulos pulmonares. Superficies pleurales y pericardio sin alteraciones. Corazón de tamaño normal. Grandes vasos mediastínicos de trayecto y calibre normales. Placas parietales aórticas calcificadas en el arco y en región sinusal, así como en el origen de arteria subclavia izquierda. No se observan linfonodos mediastínicos aumentados de tamaño. Linfonodo calcificado subcarinal derecho, similar a estudio previo. Esqueleto óseo sin lesiones destructivas evidentes.
Impresión: Nódulo pulmonar basal derecho, sin cambios respecto del estudio previo. Ateromatosis aórtica y de vasos supraaórticos.